Hallazgos: Examen con artefacto de movimiento e hipoinsuflada. Tráquea y bronquios principales permeables, de calibre normal. Tenues opacidades en vidrio esmerilado mal definidas en ambos lóbulos superiores, centrales y periféricas. Pequeños quistes pulmonares con contenido aéreo en el lóbulo inferior izquierdo, de hasta 9 mm. No se identifica condensación, nódulos, derrame pleural ni neumotórax. No se observa linfonodos mediastínicos mayores de 10 mm. Corazón de tamaño normal. Sin derrame pericárdico. Grandes vasos mediastínicos de trayecto y calibre normal. Esqueleto torácico sin lesiones infiltrativas ni traumáticas evidentes. Nódulo tiroideo derecho hipodenso, de hasta 20 mm.
Impresión diagnóstica: Hallazgos descritos compatibles con focos de neumopatía, con patrón indeterminado para neumonía por covid. No se identifica imágenes características de Aspergillosis pulmonar invasiva. Nódulo tiorideo derecho.